TC de tórax
Hallazgos: Enfisema y fibrosis pulmonar sin cambios. En el lóbulo inferior izquierdo persiste la opacidad focal nodular de igual tamaño y morfología (24 mm) que en estudio anterior. No se observa derrame pleural. Corazón y grandes vasos sin cambios. No se observan adenopatías hiliares o mediastínicas. No se observa lesiones óseas destructivas.
Impresión diagnóstica: Enfisema asociado a fibrosis sin cambios. Nódulo pulmonar persistente, sospechoso de una lesión neoplásica.